Descripción de hallazgos: Aorta torácica de calibre conservado, elongada, con algunas placas de ateroma parcialmente calcificadas a nivel del arco y en troncos supraaórticos. No se observan imágenes parietales espontáneamente hiperdensas ni flap de disección. Origen de los troncos supraaórticos permeables. Tronco de la arteria pulmonar de calibre normal. No se observa defectos de llene sugerentes de trombos en las ramas pulmonares arteriales principales. Corazón de tamaño conservado. No se observa derrame pericárdico. Linfonodos mediastínicos de tamaño normal. Vía aérea principal permeable. No se observa imágenes de condensación. Algunos nódulos pulmonares bilaterales, el mayor de 4 mm en el segmento lateral del lóbulo medio. No se observa derrame pleural ni neumotórax. Nódulo tiroideo izquierdo hipodenso de 13 mm. Pequeña hernia hiatal por deslizamiento.
Impresión: Ateromatosis cálcica aórtica y de troncos supraaórticos leve. Nódulos pulmonares bilaterales de naturaleza indeterminada. Nódulo tiroideo izquierdo. Pequeña hernia hiatal por deslizamiento.